Tomografía computada de tórax
Hallazgos: Se obtiene contraste adecuado de la arteria pulmonar y sus ramas hasta el nivel segmentario. El tronco de la arteria pulmonar se observa de calibre dentro de rangos normales. No se observa defecto de llene sugerente de trombo. Cámaras cardíacas discretamente aumentadas de tamaño. Enfermedad pulmonar difusa caracterizada por densidades reticulares y bronquiolectasias por tracción que sugieren fenómenos de fibrosis, sin un claro compromiso predominante en el eje craneo caudal y con respeto relativo de los senos costofrénicos posteriores. En algunas zonas las lesiones pulmonares tienen una clara distribución peribroncovascular. En la base derecha hay una zona de mayor confluencia con zonas de atenuación en vidrio esmerilado. También se observa algunas densidades centrolobulillares en los lóbulos superiores. No se observa derrame pleural. En mediastino medio se observa algunos linfonodos discretamente aumentados de tamaño. Abundantes placas calcificadas en las paredes aórticas en arterias coronarias. Arbol tráqueo bronquial principal permeable. Variante anatómica a derecha con un bronquio traqueal que alimenta el segmento apical del lóbulo superior derecho.
Impresión diagnóstica: Examen negativo para tromboembolismo pulmonar. Enfermedad pulmonar difusa con elementos de fibrosis sin un patrón característico de UIP. Entre los diagnósticos diferenciales considerar la posibilidad de alveolitis extrínseca.